INFORME DE TC DE TÓRAX

HALLAZGOS:
Se obtiene adecuada opacificación de la arteria pulmonar, mide 27 mm. de diámetro, y de sus ramas, sin evidenciarse defectos de llene sugerentes de tromboembolismo. Corazón de adecuado tamaño, en especial la relación ventrículo izquierdo/derecho es menor a 1. No hay derrame pericardico. Pequeños focos de atenuación en vidrio esmerilado, mal definidos, a ambos lados, especialmente a derecha. No se observa masas pulmonares ni focos de condensación. Traquea y bronquios principales permeables. No se identifican adenopatias hiliares ni mediastínicas. No se observa derrame pleural ni neumotórax. Aorta de adecuado trayecto y calibre. Nódulo subcutáneo intermamario de 8 mm. de diámetro axial., de naturaleza indeterminda. Signos de mastectomia derecha con imagen líquida en el lecho quirúrgico, de pared definida, de 8 mm de espesor y 10cm. de extensión.

IMPRESIÓN:
Examen sin evidencias de tromboembolismo pulmonar. Focos de atenuación en vidrio esmerilado, de carácter inespecífico, podrían ser de origen inflamatorio-infeccioso.